TC DE TÓRAX

HALLAZGOS:
En el territorio vascular pulmonar no se observan defectos de llene que sugieran trombos. El tronco de la arteria pulmonar de calibre normal, mide 19 mm. Corazón de tamaño normal. La relación VD - VI es menor de 1. Aorta torácica de trayecto y calibre conservado. No se observan adenopatías mediastínicas o hiliares. Tráquea y bronquios permeables. Leve engrosamiento bronquial bilateral. No se observan focos de condensación o nódulos mayores de 5 mm. No se observa derrame pleural. Estructura ósea sin lesiones destructivas o infiltrativas.

IMPRESIÓN:
Examen sin hallazgos sugerentes tromboembolismo pulmonar.